Hallazgos:
Vía aérea permeable. Tubo de traqueostomía bien posicionado. Ha disminuido de extensión el foco de condensación en el LSD, actualmente de 50 x 28 mm (previamente de 72 x 37 mm) observándose sin contenido aéreo, bien delimitado y con tenue realce periférico. Ha disminuido el foco de condensación del LID, actualmente comprometiendo el segmento basal anterior, sin realce tras la administración de medio de contraste. Disminución de número y tamaño de las numerosas opacidades nodulares bilaterales, sin cavitación actual, la de mayor tamaño de 14 mm ubicada en el segmento ápico posterior del LSI (previamente de 20 mm y cavitada), algunas con atenuación en vidrio esmerilado. Ha desaparecido el derrame pleural. No se observa derrame pericárdico. Grandes vasos mediastínicos de calibre y trayecto normales, permeables. Corazón aumentado de tamaño, con crecimiento del VI, sin cambios. Se ha retirado el catéter venoso central. Linfonodo paratraqueal inferior derecho de 10 mm, sin cambios. No se observan lesiones óseas traumáticas ni destructivas en el esqueleto toráxico.

Impresión:
Disminución de extensión absceso en LSD y del foco de neumonía necrotizante en LID. Disminución de tamaño y número de opacidades nodulares bilaterales, actualmente sin cavitación, compatibles con focos de embolias sépticas. Regresión del derrame pleural bilateral Linfonodo paratraqueal inferior derecho aumentado de tamaño, sin cambios. Cardiomegalia sin cambios.